Hallazgos: Examen técnicamente adecuado, con buena opacificación de la arteria pulmonar y sus ramas. No se observa defectos de llene sugerentes de trombos. Tronco de la arteria pulmonar mide 24 mm. Cámaras cardíacas de tamaño conservado, con relación VD/VI < a 1. Grandes vasos mediastínicos de calibre y trayecto normales. No se observa adenopatías mediastínicas. Superficies pleurales y pericardio sin alteraciones. Vía aérea central permeable. Adquisición en espiración. Aumento de atenuación global del parénquimapulmonar, de aspecto hipoventilatorio. Bandas atelectásicas bibasales. No se observa focos de condensación ni nódulos sospechosos. Catéter venoso de inserción periférica derecho con extremo distal en vena cava superior. Se ha retirado el catéter venoso izquierdo. Sonda enteral con extremo distal infradiafragmático. Aumento de volumen y densidad del tejjido adiposo mediastínico, en especial prevascular, así como en el hueco axilar, espacio subclavio y retropectoral a izquierda, asociado a pequeñas adenopatías redondas en el espesor. Múltiples lesiones hipodensas hepáticas y exofíticas en polo renal superior izquierdo, concordantes con quistes conocidos. Leve acuñamiento anterior de cuerpos vertebrales T3, T4 y T5, con menor esclerosis de las plataformas superiores actualmente. No se observa lesiones agresivas.
Impresión: Sin evidencia de tromboembolismo pulmonar. Cambios edematosos del tejido adiposo mediastínico de predominio prevascular, así como en espacios axilar, subclavio y retropectoral a izquierda. Dado el antecedente de tromboflebitis ipsilateral, se sugiere estudiar dirigidamente la permeabilidad profunda dado que este examen no logra contrastar las venas de estos territorios. Leve acuñamiento anterior de cuerpos vertebrales dorsales altos. Signos de enfermedad poliquística hepatorrenal.